TC de tórax
Descripción de hallazgos: Tráquea y árbol bronquial permeables. Dilatación bronquial cilíndrica en lóbulo medio, língula y segmentos basales de los lóbulos inferiores, sin cambios inflamatorios. En parénquima se observan atelectasias lineales bibasales. No se observa derrame pleural ni neumotórax. Corazón de tamaño normal. No se observa derrame pericárdico. Grandes vasos mediastínicos de trayecto y calibre normal. El tronco de la arteria pulmonar mide 24 mm. Aorta de trayecto y calibre conservado. Ateromatosis calcificada del arco aórtico y aorta descendente. A nivel subcarinal, paratraqueal inferior derecho y cervical inferior, se observan linfonodos discretamente aumentados de tamaño, el mayor mide 8 mm en su eje corto. Espondilosis dorsal y nódulos de Schmorl en algunos segmentos dorsales. Tornillos de anclaje en hombro derecho. Clips quirúrgicos en lecho vesicular
Impresión diagnóstica: Bronquiectasias cilíndricas basales. Ateromatosis aórtica.